Informe de TC de tórax

Descripción de hallazgos:
Árbol traqueo-bronquial principal permeable. Leve-moderado enfisema centrolobulillar bilateral y en menor medida paraseptal, de predominio de lóbulos superiores, mayor a derecha, con formación de bulas de hasta 30 mm, sin cambios significativos con respecto a estudio previo. Han desaparecido las opacidades en vidrio esmerilado del segmento anterior del LSD y lóbulo medio presentes en estudio previo. Actualmente se observan tenues opacidades en vidrio esmerilado periféricas y algunas reticulares de predominio de lóbulos inferiores. No se observan imágenes de condensación ni nódulos sospechosos mayores a 4 mm. Superficies pleurales y pericardio sin alteraciones. Corazón de tamaño normal. Tronco de arteria pulmonar aumentado de calibre, mide 35 mm. Resto de grandes vasos mediastínicos de calibre normal. Algunas pequeñas placas de ateroma calcificadas aorto-coronarias y de vasos supra aórticos. Linfonodo subcarinal de 10 mm. No se observan otros linfonodos mediastínicos aumentados de tamaño. Leve dilatación de esófago en sus tercios medio e inferior. Esqueleto torácico sin lesiones. Pequeño adenoma suprarrenal derecho. Quiste renal izquierdo.

Impresión diagnóstica:
Enfisema pulmonar. Signos de hipertensión pulmonar. Leve ateromatosis cálcica aorto-coronaria y de ramas supra-aórticas. Dilatación esofágica que puede estar en contexto de su patología de base. Pequeño adenoma suprarrenal derecho. Quiste renal izquierdo.